Hallazgos:
Árbol tráqueo-bronquial principal permeable, con secreciones traqueales. No se observa foco de condensación ni nódulos sospechosos. Atelectasias subsegmentarias de ambos lóbulos inferiores. Derrame pleural bilateral leve. Corazón de tamaño normal. Calcificaciones coronarias. Prótesis valvular aórtica. Grandes vasos mediastínicos de calibre normal, permeables. Ateromatosis aórtica cálcica. No se observa linfonodos mediastínicos aumentados de tamaño. No se observa lesión destructiva del esqueleto torácico. Suturas de esternotomía continuas.

Impresión:
Derrame pleural bilateral leve. Ateromatosis cálcica aorto coronaria.